Tomografía computada de tórax
Hallazgos: Árbol tráqueo-bronquial principal permeable. Grandes vasos mediastínicos de trayecto y calibre normal. Pulmones bien insuflados, sin sombras de condensación. Finas imágenes lineales de aspecto residual en los lóbulos inferiores. Nódulo de 5 mm en el vértice del segmento apicoposterior del lobulo superior izquierdo. Nódulo de 4 mm en el segmento apicoposterior del lobulo superior izquierdo. Nódulo de 3 mm en el segmento lingular inferior del lobulo superior izquierdo. Nódulo subpleural de 2 mm en el segmento apical del lobulo superior derecho. Nódulo de 2 mm en el segmento anterior del lobulo superior derecho. Nódulo de 3 mm en el segmento basal lateral del lobulo inferior derecho. Escasas imágenes de enfisema centroacinar en ambos pulmones (lóbulos superiores). No se observa derrame pleural. No se observa linfonodos mediastínicos aumentados de tamaño. Corazón de tamaño normal.
Impresión diagnóstica: Enfisema centroacinar leve. Pequeños nodulos pulmonares de naturaleza indeterminada